Descripción de hallazgos:
Árbol traqueo-bronquial principal permeable, con algunas secreciones endotraqueales en su interior. Parénquima pulmonar sin imágenes de condensación ni nódulos mayores de 4 mm. Opacidades reticulares hacia el aspecto posterior de ambas bases pulmonares, en posible contexto de hipoinsuflacion. Corazón de tamaño normal. No se observa derrame pericárdico. Grandes vasos mediastínicos de trayecto y calibre normales. Ateromatosis calcificada aortica. No se observan linfonodos mediastínicos aumentados de tamaño. No se observa derrame pleural. Ascenso del hemidiafragma izquierdo secundario a vólvulo gástrico caracterizado en estudio dirigido. Esqueleto torácico sin lesiones óseas destructivas.

Impresión:
Ascenso del hemidiafragma izquierdo secundario a vólvulo gástrico caracterizado en estudio dirigido. Ateromatosis calcificada aortica.